Descripción de hallazgos: Examen técnicamente limitado por artefacto de movimiento respiratorio, con buena opacificación de la arteria pulmonar y sus ramas. No se observa defectos de llene en el árbol arterial pulmonar compatibles con trombos. Aumento de calibre del tronco de la arteria pulmonar, mide 33 mm de diámetro, sin cambios significativos. Destaca corazón de tamaño aumentado, a expensas de las aurículas. Relación VD/VI < 1. Restantes vasos mediastínicos sin alteraciones. No se observa linfonodos mediastínicos aumentados de tamaño. Ha aparecido derrame pleural leve con componente cisural bilateral. Leve cantidad de líquido pericárdico. Árbol traqueo-bronquial principal permeable. No se observa imágenes de condensación ni nódulos sospechosos. Opacidad nodular de 7 mm en el segmento apical el LSD (serie 1, imagen 49) no visible en estudio previo. Aumento de tamaño de las atelectasias de los lóbulos inferiores. No se observa rasgos de fractura en los segmentos costales visualizados. Catéter venoso subclavio derecho, con extremo distal en aurícula derecha.
Impresión diagnóstica: Examen sin evidencias de TEP. Dilatación de las aurículas y del tronco de la arteria pulmonar. Leve derrame pleural bilateral. Opacidad pulmonar focal apical derecha de reciente aparición, inespecífica. Aumento de tamaño de las atelectasias bibasales.